INFORME DE TC DE TÓRAX
HALLAZGOS: Se logra adecuado contraste de la arteria pulmonar y sus ramas. No se observa defectos de llene sugerentes de tromboembolismo pulmonar. El tronco de la arteria pulmonar mide 2.2 cm. Corazón de tamaño normal. La relación ventrículo derecho/ventrículo izquierdo es menor a 1. Árbol tráqueo-bronquial principal permeable. Grandes vasos mediastínicos de trayecto y calibre normales. Ateromatosis cálcica del cayado aórtico y de arterias coronarias. Pulmones bien insuflados, sin focos de condensación ni nódulos. No se observa derrame pleural ni neumotórax. No se observa linfonodos mediastínicos aumentados de tamaño. Pequeña hernia hiatal por deslizamiento. Nodulo hipodenso de 10 mm en el lobulo tiroideo izquierdo.
IMPRESIÓN DIAGNÓSTICA: Examen negativo para tromboembolismo pulmonar. Ateromatosis cálcica aórtica y de arterias coronarias. Nodulo tiroideo.